TC de tórax
Descripción de hallazgos: Se compara con tomografia computada previa del 26.08.2013 Tráquea y bronquios fuentes permeables. Bronquiectasias cilíndricas. Persiste el engrosamiento de las paredes bronquiales asociado a fenómenos de impactación mucosa en la vía aérea periférica. Han remitido parcialmente las imágenes sugerentes de bronquiolitis infecciosa y los pequeños focos de condensación periféricos. Areas de parénquima pulmonar de menor atenuación y con vasos de pequeño No se observa derrame pleural ni neumotórax. Grandes vasos mediastínicos de calibre conservado, con placas de ateroma calcificadas en el arco aórtico y aorta descendente. Linfonodos mediastínicos prevasculares paratraqueales bilaterales superiores e inferiores y subcarinales de tamaño dentro de rangos normales.. Fractura antigua del quinto arco costal anterior derecho.
Impresión: Bronquiectasias cilíndricas y fenómenos de impactación mucosa de la vía aérea pequeña. Signos de bronquiolitis constrictiva. Remisión de los signos de bronquiolitis infecciosa.